TC DE TÓRAX
HALLAZGOS: Vía aérea principal permeable. No se observan focos de condensación. No se observan signos sugerentes de enfermedad pulmonar difusa. Densidades parenquimatosas de aspecto residual en la língula. No se observa derrame pleural. Grandes vasos mediastínicos de calibre y trayecto conservados. Linfonodos mediastínicos de tamaño normal. Linfonodos hiliares de hasta 6 mm. Pequeña hernia hiatal por deslizamiento y discreta dilatación del esófago distal.
IMPRESIÓN: Examen sin evidencia de enfermedad pulmonar intersticial. Resto del estudio sin hallazgos significativos.